Tomografía computada de tórax
Hallazgos: Tráquea y bronquios permeables. Leve mayor compromiso del engrosamiento intersticial bilateral, más evidente en lóbulo superior derecho e inferior izquierdo. Discreto aumento de las áreas de vidrio esmerilado peribroncovascular, identificando algunos pequeños focos en el lóbulo superior derecho y en base del hemitórax izquierdo, de aspecto congestivo. Moderado ascenso del hemidiafragma derecho y atelectasia parcial del lóbulo inferior ipsilateral y subsegmentario en lóbulo medio, que no han variado significativamente. Persisten además bandas atelectásicas subsegmentarias en lóbulo inferior izquierdo y língula. No se han agregado nódulos pulmonares de aspecto sospechoso. No se identifican focos de condensación categóricos. Leve derrame pleural bilateral, algo mayor a derecha. No se observa derrame pericárdico. Corazón aumentado de tamaño. Extensas calcificaciones en vasos coronarios. Grandes vasos mediastínicos de calibre conservado. Arteria pulmonar de calibre normal. Placas ateromatosas calcificadas aórticas y en vasos supraaórticos. No se han agregado adenopatías en mediastino. Esqueleto torácico sin lesiones infiltrativas evidentes. Diminución de altura del aspecto anterior del cuerpo vertebral de T6. Cambios degenerativos de la columna dorsal. Glándula tiroides levemente heterogénea.
Impresión diagnóstica: Engrosamiento intersticial y focos de opacidad en vidrio esmerilado de aspecto congestivo, que han aumentado respecto a estudio previo. Ascenso del hemidiafragma derecho y compromiso atelectásico pulmonar, sin cambios significativos. Leve derrame pleural bilateral. Cardiomegalia. Resto sin variación.